Descripción de hallazgos:
Estudio con artefactos de movimiento. Árbol traqueo-bronquial principal permeable. Extensas opacidades en vidrio esmerilado difusas y bilaterales, asociadas a engrosamiento septal con patrón en empedrado. El compromiso parenquimatoso es mayor del 70% del volumen pulmonar. No se observan focos de condensación categóricos. Mínimo derrame pleural izquierdo. Corazón de tamaño normal. Calcificaciones del plano valvular aórtico. Grandes vasos mediastínicos de trayecto y calibre normales. Calcificación parietal aórtica y de vasos supraaórticos. No se observan linfonodos mediastínicos ni axilares aumentados de tamaño. Esqueleto torácico sin lesiones infiltrativas ni traumáticas. Calcificaciones en el tejido mamario derecho.

Impresión diagnóstica:
Extenso compromiso en vidrio esmerilado bilateral altamente altamente sospechoso de neumonia covid19. Mínimo derrame pleural izquierdo. Ateromatosis aórtica y de vasos supraaórticos.